Informe de TC de tórax
Descripción de hallazgos: Vía aérea principal permeable. No se observa focos de condensación ni nódulos pulmonares mayores de 4 mm. No se observa derrame pleural. Grandes vasos mediastínicos permeables y de calibre normal, con algunas calcificaciones parietales aórticas. Corazón de tamaño conservado. Calcificaciones en arterias coronarias. Linfonodos mediastínicos de tamaño normal. Esqueleto torácico sin lesiones destructivas. Acentuada incurvación escoliótica de columna dorsal superior de convexidad izquierda.
Impresión: Sin evidencias de diseminación secundaria. Ateromatosis aórtica y coronaria.